TOMOGRAFÍA COMPUTADA DE TÓRAX

HALLAZGOS:
Se logra adecuada opacificación de la arteria pulmonar y sus ramas. No se observan defectos de llene sugerentes de trombos. Tronco de la arteria pulmonar mide 23 mm de diámetro. Relación VD/VI menor a 1. Restantes vasos mediastínicos de calibre conservado. Corazón de tamaño normal. No se observa derrame pleural ni pericárdico. No se observan linfonodos mediastínicos, hiliares ni parietales aumentados de tamaño. Árbol traqueo-bronquial principal permeable. Pulmones adecuadamente insuflados. Nódulo sólido de 4 mm en segmento posterior del LID, presente en estudio previo. Estructura ósea sin hallazgos significativos.

IMPRESIÓN:
Examen sin evidencia de tromboembolismo pulmonar actual. Nódulo pulmonar derecho de naturaleza indeterminada.